TC de tórax
Descripción de hallazgos: Vía aérea principal permeable, de paredes engrosadas en forma difusa, con dilatación de tráquea y bronquios principales y algunas bronquiectasias cilíndricas en lóbulo medio, língula y lóbulos inferiores. No se observa focos de condensación ni nódulos pulmonares de carácter sospechoso. Enfisema pulmonar paraseptal buloso. Opacidades reticulares pulmonares bilaterales periféricas de predominio basal, asociadas a vidrio esmerilado y bronquiolectasias y bronquiectasias por tracción, sin panalización. No se observa derrame pleural. Imagen ovalada hiperdensa pleural basal izquierda de aproximadamente 28 mm, engrosamiento pleural hiperdenso en lóbulos superiores y material de sutura pleural apical derecho. Imagen ovalada con contenido aéreo de 53 x 17 mm posterior y superior derecha, posiblemente neumotórax loculado residual pequeño. Grandes vasos mediastínicos de calibre normal. Placas de ateroma calcificadas parietales aórticas y en troncos supraaórticos. Corazón de tamaño normal, con extensas calcificaciones en arterias coronarias. No se observa derrame pericárdico. Linfonodo de 15 mm paratraqueal inferior derecho. Linfonodos subcarinales parcialmente calcificados. Sin lesiones óseas de carácter destructivo.Secuela traumática en el cuarto arco costal anterior izquierdo. Algunos divertículos en porciones visibles del colon, sin signos de complicación.
Impresión: Extenso enfisema y enfermedad pulmonar difusa con fibrosis, con patrón de probable UIP. Ateromatosis aortocoronaria. Adenopatía paratraqueal inferior derecha. Cambios de aspecto postquirúrgico pleurales bilaterales.